INFORME DE TC DE TÓRAX

HALLAZGOS:
Se realiza adquisición helicoidal desde los ápices a las bases pulmonares posterior a la administración del medio de contraste endovenoso. Se logra adecuada opacificación de arteria pulmonar y sus ramas hasta el nivel subsegmentario. Se identifican dos pequeños defectos de llene , lineales, a nivel subsegmentario en lóbulo superior izquierdo. Relación VD - VI menor a 1. El tronco de la arteria pulmonar mide 23 mm. Tráquea y bronquios principales permeables, de calibre conservado. Corazón aumentado de tamaño en forma global. No se identifica derrame pericárdico. No se identifican adenopatías mediastínicas. Foco de relleno alveolar a nivel del segmento basal posterior derecho, con un área focal de menor densidad en su espesor. Bandas atelectásicas subsegmentarias bibasales. Leve derrame pleural derecho. No se identifica neumotórax. Lesiones de aspecto quístico en el parénquima hepático la mayor de cuales se ubica en el lóbulo hepático izquierdo y alcanza 23 mm de diámetro mayor. Pequeña lesión de aspecto quístico renal izquierda de 10 mm de diámetro,. Múltiples lesiones líticas de aspecto agresivo que comprometen todos los cuerpos vertebrales y el esternón. Se identifica un acuñamiento anterior de un cuerpo vertebral dorsal, con leve esclerosis de su plataforma superior. Fractura consolidada del cuerpo esternal.

IMPRESIÓN:
Signos de tromboembolismo pulmonar de nivel subsegmentario, dada su morfología pudiera ser antiguo. Pequeño foco de condensación basal derecho, con un área hipodensa en su espesor que plantea la posibilidad de infarto pulmonar. Leve derrame pleural derecho. Bandas atelectásicas bibasales. Cardiomegalia. Lesiones de aspecto quístico hepáticas y renal izquierdo. Lesiones oseas liticas en Columna dorsolumbar y esternón, con fractura flexocompresiva de un cuerpo vertebral dorsal, de aspecto antiguo.